TC de tórax
Hallazgos: Tráquea y bronquios principales permeables. Pulmones presentan atelectasias completa del lóbulo inferior izquierdo y parcial del lóbulo inferior derecho. No se identifican nódulos sospechosos. Derrame pleural moderado a izquierda y leve a derecha. Derrame pericárdico leve. Linfoadenopatías paracardíacas de hasta 6mm. Linfonodos axilares bilaterales de aspecto reactivo de hasta 12 mm. Corazón de tamaño normal. Grandes vasos mediastínicos de calibre y trayecto normal. Vía venosa en la aurícula derecha. Sonda enteral con extremo distal intraabdominal. Esqueleto torácico sin lesiones infiltrativas.
Impresión diagnóstica: Derrame pleural bilateral, moderado a izquierda. Atelectasia secundaria de lóbulos inferiores Leve derrame pericárdico.